TOMOGRAFÍA COMPUTADA DE TÓRAX
HALLAZGOS: Árbol traqueo-bronquial principal permeable. Pulmones sin imágenes de condensación. Ha disminuido de tamaño el nódulo del segmento apicoposterior del LSI, mide 3 mm (previo 5 mm, imagen 39), persiste sin cambios el nódulo subpleural lingular de 6 mm (imagen 103) y aumento de 3 a 4 mm en el segmento apical del LSD (imagen 61). No se identifica derrame pleural. Corazón de tamaño normal. No se observa derrame pericárdico. Grandes vasos mediastínicos de trayecto y calibre conservados. No se identifica adenopatías mediastínicas. Esqueleto torácico sin lesiones de aspecto infiltrativo evidentes. Catéter venoso central con extremo distal en aurícula derecha.
IMPRESIÓN: Nódulos pulmonares bilaterales, uno de ellos de leve menor tamaño y otro de leve mayor tamaño.